TOMOGRAFÍA COMPUTADA DE TÓRAX
DESCRIPCIÓN DE HALLAZGOS: Se dispone de tomografía de junio 2012 para comparar. HALLAZGOS: Persiste un nódulo de 3 mm. cercano a la cisura mayor derecha en el segmento anterior del lóbulo inferior derecho. Persiste una opacidad aplanada de 5 mm. adosada a la cisura menor en el segmento medial del lóbulo medio. Persiste también nódulo para-cisural de 2-3 mm. en torno a la cisura mayor izquierda (segmento superior del lóbulo inferior izquierdo). Persisten nódulos subpleurales en segmento superior del lóbulo inferior derecho y segmento basal posterior de este mismo lóbulo. Leve enfisema caracterizado por focos centro acinares, sin variación. No observo aparición de nuevos nódulos ni otras lesiones pulmonares. La aorta y la arteria pulmonar son de calibre normal, no hay adenopatías mediastínicas. Corazón de tamaño normal.
IMPRESIÓN DIAGNÓSTICA: Control de diminutos nódulos pulmonares, que han permanecido estables, no se han agregado nuevos nódulos. Mínimo enfisema.